TC DE TÓRAX

HALLAZGOS:
Examen limitado por adquisición en espiración. Vía aérea principal permeable. Fenómenos atelectásicos en lóbulos inferiores. Tenue opacidad en vidrio esmerilado en la periferia del segmento medial del lóbulo medio, inespecífica. Mínimo enfisema pareseptal en lóbulos superiores. Leve derrame pleural bilateral mayor a izquierda. No se observa neumotórax. Aorta torácica de calibre conservado, con algunas placas de ateroma parietales parcialmente calcificadas y en tronco supraaórticos. El tronco de la arteria pulmonar mide 31 mm. Cámaras cardíacas de tamaño conservado. Calcificaciones en arterias coronarias. Leve cantidad de líquido pericárdico. Linfonodos mediastínicos e hiliares de hasta 10 mm, algunos calcificados. Leve dilatación del esófago, con contenido líquido y gas. Fracturas costales bilaterales múltiples de aspecto antiguo. Disminución de altura de cuerpos vertebrales dorsales superiores. Neumoperitoneo. Algunas burbujas de gas en las partes blandas supraclaviculares izquierdas, paravertebrales bilaterales y en el canal raquídeo.

IMPRESIÓN:
Leve derrame pleural bilateral. Enfisema pulmonar leve. Leve aumento de calibre del tronco de la arteria pulmonar. Ateromatosis cálcica aórtica, de troncos supraaórticos y arterias coronarias. Discreto enfisema de las partes blandas paravertebrales y supraclaviculares izquierdas.